TOMOGRAFÍA COMPUTADA DE TÓRAX

HALLAZGOS:
Árbol traqueo bronquial principal permeable. No se observan zonas de estenosis. No se observa nódulos ni focos de condensación pulmonar. Las estructuras vasculares mediastínicas no presentan alteraciones, salvo algunas placas calcificada en las paredes aórticas. Cámaras cardíacas aumentadas de tamaño. No se observa derrame pericárdico.